Hallazgos:
Examen limitado por hipoinsuflación pulmonar y artefacto de movimiento. Árbol traqueo-bronquial principal permeable. Imágenes de vidrio esmerilado difuso parcheado bilateral, probablemente por fenómeno hipoventilatorio. No se observan imágenes de condensación ni nódulos mayores de 4 mm. Superficies pleurales y pericardio sin alteraciones. Corazón aumentado de tamaño. Calcificaciones aórticas parietales, en sus ramas coronarias y en la válvula aórtica. Grandes vasos mediastínicos de trayecto y calibre normales. Linfonodo retrotraqueal derecho aumentado de tamaño, mide 10mm en su eje menor, de aspecto inespecífico. Espondilosis dorsal multisegmentaria. Foco de enostosis en quinta costilla izquierda.

Impresión:
Cardiomegalia. Adenopatía retrotraqueal derecha, inespecífica. Calcificaciones aortocoronarias y valvular aórtica.